TC de tórax
Antecedentes: Estudio de vasculatura para instalación de catéter de hemodiálisis. Enfermedad renal crónica.
Hallazgos: Vena yugular interna derecha con importante estenosis, sin flujo visible. Vena subclavia derecha de calibre conservado. Disminución de calibre del tronco venoso braquiocefálico derecho, mide 4 mm. El tronco venoso braquiocefálico izquierdo de calibre conservado, presenta un trombo periférico en la región inferior que disminuye levemente calibre. La vena subclavia y axilar izquierda permeables, de calibre conservado, sin imágenes sugerentes de trombos. Disminución de calibre de la vena yugular interna izquierda en la región cervical inferior con recuperación del lumen previo a la desembocadura en la vena subclavia. Vena cava inferior de calibre normal, permeable, sin trombos. Circulación colateral por la pared torácica. No se observa defectos de llene en el árbol arterial pulmonar compatibles con trombosis. El tronco de la arteria pulmonar que mide 25 mm de diámetro. Cámaras cardiacas son de tamaño conservado con relación de VD/VI menor a 1. Grandes vasos mediastínicos arteriales permeables, de calibre y trayecto normales. Pequeñas placas ateromatosas calcificadas no obstructivas en arteria subclavia izquierda y arterias coronarias. No se observan linfonodos mediastínicos aumentados de tamaño. Pericardio sin alteraciones. Nódulo con atenuación en vidrio esmerilado y componente denso en el lóbulo superior derecho de hasta 26 mm de diámetro, de contornos parcialmente definidos, asociado a pequeña calcificación y una banda parenquimatosa que se extiende a la superficie pleural. El componente denso mide hasta 10 mm. Pequeño nódulo calcificado de 5 mm pleuro-parenquimatso en el segmento basal posterior derecho del lóbulo inferior. Engrosamiento pleural basal posterior bilateral adyacente a los arcos costales posteriores, no se observa derrame pleural. Vía aérea principal permeable. No se observan imágenes de condensaciones. Atelectasias lineales en ambos lóbulos inferiores y lingula. Mínimo retículo y vidrio esmerilado bibasal. Espondilosis dorsal, no se observan lesiones óseas traumáticas ni destructivas. Foco de esclerosis en T10 sin cambios.
Impresión diagnóstica: Estenosis de venas yugulares y del tronco venoso braquiocefálico derecho. Trombo periférico en el tronco venoso braquiocefálico izquierdo. Nódulo con atenuación en vidrio esmerilado en el lóbulo superior derecho que puede corresponder a una lesión inflamatoria versus neoplásica. Se sugiere controlar en 6 semanas. Ateromatosis coronaria y de arteria subclavia izquierda.